Tomografía computada de tórax
Hallazgos: Árbol tráqueo principal permeable. No se observan focos de condensación ni nódulos mayores a 4 mm. Nódulos calcificados bilaterales, sin cambios. Mínimo enfisema paraseptal apical derecho, sin cambios. Cambios de aspecto post actínicos bi basales, sin cambios. No observo derrame pleural. Corazón de tamaño normal. Grandes vasos mediastínicos de trayecto y calibre normal. Placas de ateromas calcificadas aórticas y coronarias. No observo linfonodos mediastínicos aumentados de tamaño. Estómago ascendido con anastomosis esófago - gástrica, amplia. Esqueleto torácico sin lesiones óseas traumáticas ni destructivas evidentes.
Impresión: Examen sin evidencias de diseminación intra torácica. Cambios de aspecto cicatricial en ambos lóbulos inferiores, sin cambios. Ateromatosis aórtica y de vasos coronarios.